TOMOGRAFÍA COMPUTADA DE TÓRAX
HALLAZGOS: Árbol tráqueo-bronquial principal permeable. Nódulos centrolobulillares en ambos lóbulos superiores y tenue opacidad en vidrio esmerilado en la periferia pulmonar, de predominio en lóbulos inferiores, sin panalización. Bronquiectasias con impactación mucosa en lóbulo medio. Bandas atelectásicas retractiles en lóbulo medio y lóbulos inferiores. Grandes vasos mediastínicos de trayecto y calibre normales. Placas de ateroma calcificadas en aorta, troncos supraoórticos y arterias coronarias. Nódulos calcificados en ambos lóbulos inferiores, el mayor a izquierda de 5 mm, benignos. No se observa derrame pleural. No se observa linfonodos mediastínicos aumentados de tamaño. Corazón de tamaño normal. Aumento difuso de tamaño de la glándula tiroides, con extensión al mediastino anterior.
IMPRESIÓN: Tenue compromiso insterticial inespecifico. Bronquiectasias del LM. Multiples atelectasias retractiles. Ateromatosis cálcica de aorta, troncos supraaórticos y arterias coronarias. Bocio parcialmente intratoracico.